TOMOGRAFÍA COMPUTADA DE TÓRAX

ANTECEDENTES:
Control de neumonía. Se cuenta con tomografía del 20 de agosto para comparar.

DESCRIPCIÓN DE HALLAZGOS:
Tubo traqueal bien situado. Tráquea y bronquios permeables. Tubo de drenaje pleural derecho sin cambios de posición. Ha aumentado el neumotórax derecho al comparar con estudio previo, actualmente es moderado. Ha disminuido los focos de condensación pulmonar bilateral, opacidades en vidrio esmerilado y opacidades nodulares visualizados previamente. Mayor atelectasia en los lóbulos inferiores. No han aparecido otros focos de condensación. Derrame pleural bilateral de mayor cuantía que en estudio previo. El tubo de drenaje pleural izquierdo no se encuentra en relación con el derrame. Aorta torácica y arteria pulmonar sin cambios. No se observan adenopatías hiliares o mediastínicas. Vía venosa en la aurícula derecha. Leve derrame pericárdico, sin variaciones. Estructura ósea sin lesiones destructivas o infiltrativas.

IMPRESIÓN:
Disminución de los focos de condensación pulmonar bilateral. Aumento del neumotórax derecho. Derrame pleural bilateral de mayor cuantía que en estudio anterior.